Hallazgos: No se observan defectos de llene en el árbol arterial pulmonar compatibles con trombos. Tronco de la arteria pulmonar de 29 mm de diámetro. Cámaras cardiacas de tamaño conservado, con relación VD/VI < 1. Grandes vasos mediastínicos sin alteraciones. No se observan linfonodos mediastínicos aumentados de tamaño, mayores de 10mm.. Superficies pleurales y pericardio sin alteraciones. Árbol traqueo-bronquial principal permeable. Opacidades de relleno alveolar en el segmento anterior del lóbulo superior izquierdo y en la língula correspondiendo a foco de condensación de posible origen inflamatorio infeccioso. Se observan algunos nódulos pulmonares derechos de hasta 5mm. Atelectasias subsegmentarias en el lóbulo medio y língula. Esqueleto torácico sin lesiones traumáticas ni infiltrativas evidentes. Hernia de Bochdalek derecha. Hernia hiatal por deslizamiento.
Impresión diagnóstica: Examen sin evidencias de tromboembolismo pulmonar. Condensación en lóbulo superior izquierdo de posible origen inflamatorio-infeccioso. Nódulos pulmonares derechos de aspecto indeterminado que podrían estar en el mismo contexto, se sugiere controlar. Atelectasias subsegmentarias bilaterales. Hernia de Bochdalek derecha. Hernia hiatal.